INFORME DE TC DE TÓRAX
HALLAZGOS: Examen limitado por artefacto de movimiento. Pulmones hipoinsuflados. Vía aérea principal y ramas principales permeables. Defectos de llene en arteria para el segmento anterior del LSD, lóbulo inferior derecho y ramas segmentarias para el lóbulo inferior. Opacidades pulmonares atelectásicas bibasales asociadas a moderado derrame pleural bilateral mayor a derecha. No se identifica neumotórax. No se identifican nódulos pulmonares evidentes. Grandes vasos mediastínicos de configuración habitual. No se identifican linfonodos mediastínicos aumentados de tamaño. Silueta cardiaca de tamaño normal. Percardio sin alteración. Incidentalmente, se identifica neumoperitoneo. Lesión focal hepática en el lóbulo hepático izquierdo de aspecto quístico que mide 3 cm. Además incidentalmente se identifica de líquido intraabdominal periesplénico y perihepático.
IMPRESIÓN: Tromboembolismo pulmonar sin signos de sobrecarga ventricular derecha. Condensaciones atelectásicas bilaterales asociadas a la presencia de moderado derrame pleural bilateral. Neumoperitoneo. Lesión focal hepática de aspecto quístico. Leve cantidad de líquido libre intraabdominal.